TC de tórax
Hallazgos: Árbol traqueo-bronquial principal permeable. Enfisema centrolobulillar pulmonar moderado. Parénquima pulmonar sin imágenes de condensación ni nódulos sospechosos. Superficie pleural y pericardio sin alteraciones. Corazón de tamaño conservado. Calcificaciones en arterias coronarias. Grandes vasos mediastínicos de trayecto y calibre conservado. Linfonodos mediastínicos de tamaño conservado. No se observa lesiones óseas traumáticas ni destructivas.
Impresión: Sin evidencias diseminación torácica de primario conocido. Enfisema pulmonar. Ateromatosis coronaria.